TC de tórax
Hallazgos: Árbol traqueobronquial principal permeable. No se observan linfonodos mediastínicos aumentados de tamaño. Corazón de tamaño normal. No se observa derrame pericárdico. Pulmones bien insuflados. Banda atelectásica de aspecto cicatricial en lóbulo superior izquierdo. Nódulo calcificado de 5 mm en lóbulo medio. No se observan focos de condensación ni otras imágenes nodulares. Grandes vasos mediastínicos sin alteraciones. Pequeña colección liquida encapsulada en la región mamaria izquierda, sin cambios significativos con respecto a control previo.
Impresión: Sin evidencias de diseminación intratorácica. Pequeña colección liquida residual en la pared torácica izquierda.